Hallazgos:
Aorta toráxica de trayecto y calibre normal, con alguna placas ateromatosas no complicadas en el istmo de la aorta y en el tronco arterial braquiocefálico derecho. No se observa hematoma intramural, disección aórtica ni ulcera de placa. Grandes vasos mediastínicos de trayecto y calibre normal. Arteria pulmonar a nivel de la bifurcación de calibre normal. No se observan defectos de llene sugerentes de trombos en arteria pulmonar. Árbol tráqueo-bronquial principal permeable. Pulmones bien insuflados, sin imágenes de condensación ni nódulos. No se observa derrame pleural. No se observa linfonodos mediastínicos aumentados de tamaño.

Impresión:
Ateromatosis cálcica aórtica y del tronco arterial braquicefálico derecho. Resto del examen sin hallazgos de significado patológico.